TC DE TÓRAX

DESCRIPCIÓN DE HALLAZGOS:
Árbol traqueo-bronquial principal permeable con tubo endotraqueal a 52 mm de la carina. Enfisema centrolobulillar bilateral, de predominio en lóbulos superiores. Derrame pleural bilateral mayor a derecha, sin signos de tabicación ni con densidad en rango líquido. Atelectasias parciales de ambos lóbulos inferiores en relación al derrame. Corazón de tamaño normal. Pericardio sin alteraciones. Grades vasos mediastínicos de trayecto y calibre normales. Leve ateromatosis aortica. No se observan linfonodos mediastínicos aumentados de tamaño. Catéter yugular derecho con extremo distal en vena cava superior. Sonda enteral con extremo distal en duodeno. Fracturas de los arcos costales de la séptima a la novena costillas izquierdas. Sin otras lesiones traumáticas ni infiltrativas en el esqueleto torácico. Catéter basal izquierdo con extremo fuera de la cavidad torácica.

IMPRESIÓN:
Derrame pleural bilateral mayor a derecha. Atelectasias bibasales en relación al derrame. Enfisema centrolobulillar. Ateromatosis aortica. Fracturas costales izquierdas recientes.